TC de tórax

Hallazgos:
Árbol traqueobronquial principal permeable. Leve enfisema pulmonar paraseptal. Engrosamiento septal interlobulillar bilateral asociado a tenue vidrio esmerilado difuso bilateral de distribución parcheada. Parénquima pulmonar sin imágenes de condensación ni nódulos de carácter sospechoso. No se observa derrame pleural. Corazón de tamaño aumentado a expensas del ventrículo izquierdo y las aurículas. Disminución de grosor parietal del VI, especialmente la pared lateral. Leve derrame pericárdico. Calcificaciones coronarias. Troncos supraaórticos elongados, la arteria subclavia derecha presenta dos puntos de acodamiento, lateral al primer arco costal. Grandes vasos mediastínicos permeables. Dilatación del tronco arteria pulmonar, mide 34 mm y de la aorta ascendente, esta alcanza los 45 mm. Ateromatosis parcialmente calcificada de la aorta, con placas hipodensas de superficie irregular en la aorta ascendente, arco y en la aorta descendente distal. Linfonodos mediastínicos de tamaño conservado, alguno de ellos calcificados. No se aprecia lesiones óseas destructivas. Cambios degenerativos de la columna dorsolumbar, con retrolistesis de T12. Secuela de fractura del noveno arco costal anterior izquierdo.

Impresión:
Algunos signos de enfermedad pulmonar difusa, de patrón indeterminado. Leve enfisema pulmonar. Dilatación de arteria pulmonar y de la aorta ascendente. Cardiomegalia. Leve derrame pericárdico. Ateromatosis aortocoronaria.